TC de tórax

Hallazgos:
Árbol traqueo-bronquial principal permeable. Engrosamiento intersticial intralobulillar, subpleural, predominantemente en segmento superior del lóbulo inferior derecho. Focos de aumento de atenuación en vidrio esmerilado de distribución predominantemente peribroncovascular en el lóbulo inferior derecho. Escasa imagenes en vidrio esmerilado en el lóbulo inferior izquierdo. Algunos bronquiolos dilatados, sin engrosamiento de la pared, en relación a las áreas descritas. Nódulo subsólido, lobulado de 9 mm en el segmento basal lateral del lóbulo inferior (imagen 246). Superficies pleurales y pericardio sin alteraciones. Corazón de tamaño normal. Grandes vasos mediastínicos de trayecto y calibre normales. Placas calcificadas en aorta abdominal y torácica, de vasos supra-aórticos y coronarias. No se observan linfonodos mediastínicos aumentados de tamaño. Esqueleto torácico con lesiones degenerativas, osteofitos en columna dorsal media y baja. Estómago dilatado, con abundante contenido en su interior y engrosamiento parietal de aspecto neoplásico.

Impresión diagnóstica:
Focos de aumento atenuación en vidrio esmerilado peribronquiales, de aspecto inflamatorio - Infeccioso. Reticulado subpleural bilateral inespecífico. Pequeño nódulo subsólido basal derecho. Ateromatosis aórtica, supra-aórtica y coronaria